TC DE TÓRAX
HALLAZGOS: Árbol traqueo-bronquial principal permeable. Múltiples nódulos pulmonares bilaterales, el mayor de 9mm en la base derecha, (imagen 95/147), que pueden corresponder a implantes secundarios. Leve derrame pleural derecho, asociado a realce pleural, que puede estar en contexto de empiema. Se observan focos de condensación basal derecho. En la base izquierda se identifica una estructura tubular que sigue trayectos linfáticos, que pudiera corresponder a implante secundario linfático. Pericardio sin alteraciones. Corazón de tamaño normal. Grandes vasos mediastínicos de trayecto y calibre normales. Ateromatosis aortica y coronaria. No se observan linfonodos mediastínicos aumentados de tamaño. Múltiples lesiones osteoblasticas en columna dorsal. Asimetría de partes blandas extra torácicas con menor volumen de la región mamaria derecha.
IMPRESIÓN: Múltiples nódulos pulmonares bilaterales que pueden corresponder a implantes secundarios. Estructura tubular en base izquierda, que pudiera corresponder a implante linfático secundario. Múltiples lesiones osteoblasticas en columna dorsal de aspecto secundario. Focos de condensación basal derechos. Signos de pequeño empiema pleural derecho. Asimetría de partes blandas extratoracicas con menor volumen de la región mamaria derecha, correlacionar con antecedentes quirúrgicos